Descripción de hallazgos:
Árbol traqueo-bronquial principal permeable. Engrosamiento bronquial difuso bilateral. No se identifican focos de condensación ni nódulos de aspecto sospechoso. Opacidades en vidrio esmerilado peribronquiales bilaterales mayores en ambos lóbulos inferiores, zonas medias y en segmento anterior del lóbulo superior izquierdo. Engrosamiento septal liso bilateral de predominio en lóbulos inferiores. Moderado derrame pleural izquierdo y leve a moderado derecho de densidad líquida, observando a derecha un lóculo intracisural que se corresponde con la imagen densa visualizada en radiografía. Existe discreto realce liso de la pleura, sin engrosamientos nodulares evidentes. Atelectasias subsegmentarias bilaterales, mayor en lóbulos inferiores. Leve derrame pericárdico. Corazón aumentado de tamaño a expensas de cámaras izquierdas. Calcificación en el plano valvular mitral y en vasos coronarios. Aorta torácica de calibre normal, con placas ateromatosas mixtas. Troncos supraaórticos de origen habitual, permeables , con placas ateromatosas mixtas. Tronco la arteria pulmonar de calibre normal, mide 28 mm. Adenopatías paratraqueales derechas, hiliares bilaterales y subaórticas de hasta 13 mm. Esqueleto torácico sin lesiones agresivas evidentes. Imagen esclerótica del sexto arco costal anterior izquierdo, que puede corresponder a un foco de enostosis. Nódulos tiroideos hipodensos de hasta 6 mm a izquierda. En segmento hepático VII se identifica la lesión hipodensa subcapsular de morfología algo cuneiforme, inespecífica.

Impresión:
Moderado derrame pleural bilateral, con un lóculo intracisural a derecha, que se correlaciona con imagen visualizada en radiografía. Signos de congestión pulmonar. Opacidades en vidrio esmerilado peribronquiales bilaterales de posible origen congestivo. Parece menos probable inflamatorio infeccioso. Cardiomegalia, con signos de crecimiento de cavidades izquierdas. Leve derrame pericárdico. Ateromatosis aortocoronaria y de vasos supraaórticos. Adenopatías mediastínicas e hiliares. Nódulos tiroideos. Lesión hipodensa subcapsular hepática derecha, indeterminada en este estudio. Correlacionar con antecedentes quirúrgicos.